INFORME DE TC DE TÓRAX
DESCRIPCIÓN DE HALLAZGOS: No se observan nodulos pulmonares. Enfisema centrolobulillar mayor en los lóbulos superiores. Placas pleurales bilaterales, algunas de ellas parcialmente calcificadas, a derecha asociada a un foco de atelectasia cicatricial (redonda) en el LID en el segmento posterior y superior. Árbol tráqueo-bronquial principal permeable. Aterosclerosis aortica difusa en el cayado y la aorta descendente con algunas placas de superficie posiblemente ulceradas. Vena cava izquierda persistente que drena en el seno coronario. La porción de vena cava superior derecha no alcanza la aurícula y drena la vena acigos hacia los troncos braquiocefalicos. El drenaje a la aurícula se realiza a través de la vena cava izquierda. Linfondos mediastinicos normales Corazón de tamaño normal.
IMPRESIÓN: Sin hallazgos de diseminación secundaria intratoracica. Signos de enfermedad pleural relacionada al asbesto. Atelectasia redonda en el LID. Aterosclerosis aortica Retorno venoso sistémico superior a través de vena cava superior izquierda persistente como variante.